TC de tórax

Hallazgos:
Arbol tráqueo bronquial principal permeable. No se observa foco de condensación. No se observa derrame pleural. Finas bandas atelectásicas en los lóbulos inferiores. El tronco de la arteria pulmonar se observa de calibre normal. Adenopatías axilares y mediastínicas sin cambios con respecto a tomografía previa. Cámaras cardíacas de tamaño normal.